TC de tórax
Hallazgos: Árbol traqueo-bronquial principal permeable. No se observa focos de condensación. Nódulo de 11 mm con calcificación central en segmento anterior del lóbulo superior izquierdo (imagen 57). Otro nódulo de 7 mm en segmento anterior del lóbulo superior derecho (imagen 113). Dos nódulos de 8 mm en el lóbulo medio (imagen 174 y 193). Nódulo de 5 mm en segmento basal lateral del lóbulo inferior derecho (imagen 176). Nódulo de 9 mm en segmento basal posterior del lóbulo inferior izquierdo (imagen 230). Otros pequeños nódulos bilaterales menores de 5 mm. Superficies pleurales y pericardio sin alteraciones. Corazón de tamaño normal. Ateromatosis cálcica de arterias coronarias. Grandes vasos mediastínicos de trayecto y calibre normal. Ateromatosis cálcica de la raíz aórtica, arco aórtico y aorta descendente. Adenopatía mediastínica subcarinal de 11 mm de centro hipodenso. Dos pequeñas adenopatías en cadena mamaria interna derecha de hasta 4 mm. Adenopatía cervical inferior izquierda, por detrás de la clavícula, de 16 mm. Esqueleto torácico sin lesiones traumáticas ni destructivas. Adenopatías retroperitoneales de hasta 26 mm, también de centro hipodenso. Pelvis renal izquierda prominente, lo que puede corresponder a hidronefrosis.
Impresión: Nódulos pulmonares bilaterales, adenopatías mediastínicas, cervical inferior izquierda y retroperitoneales compatibles con implantes secundarios. Ateromatosis aorto-coronaria.